TC de tórax
Descripción de hallazgos: Válvula aórtica tricúpide. Engrosamiento valvular y gruesas calcificaciones, con limitación de su apertura, concordante con el antecedente de estenosis. Raíz aórtica de diámetro normal. El anillo valvular mide 27 mm, la región sinusal 36 mm y la unión sinotubular 31 mm. Dilatación de aorta ascendente con un diámetro máximo de 45 mm. Cayado aórtico y aorta descendente de calibre normales, con placas de ateroma. Corazón de tamaño normal. Pericardio sin alteraciones. Calcificaciones en arterias coronarias. Linfonodos hiliares y mediastínicos normales. Tráquea y bronquios permeables. Parénquima pulmonar sin focos de condensación ni nódulos mayores de 10 mm. Leves cambios fibrosos subpleurales en el lóbulo superior izquierdo. No se observa derrame pleural. No se observa lesiones óseas destructivas. Glándula tiroides aumentada de tamaño y con una gruesa calcificación en el lóbulo derecho. Pequeña hernia hiatal por deslizamiento.
Impresión: Estenosis aórtica. Dilatación aneurismática de aorta ascendente. Ateromatosis aórtica y coronaria. Bocio.